TC de tórax

Descripción de hallazgos:
Aorta torácica de calibre normal y permeable, sin evidencia de disección ni dilataciones aneurismáticas. Troncos supraaórticos y ramas viscerales de calibre conservado, sin signos de disección. Arteria pulmonar de calibre conservado, miden 23 mm Corazón de tamaño normal. Tráquea y bronquios permeables. No se observan focos de condensación o nódulos mayores de 5 mm. Atelectasias subsegmentarias bibasales. No se identifica derrame pleural ni pericárdico. No se observan adenopatías mediastínicas aumentadas de tamaño.

Impresión diagnóstica:
Estudio angiográfico sin hallazgos patológicos.